Tomografía computada de tórax
Descripción de hallazgos: Traquea y bronquios principales permeables. Obliteración de bronquios para segmentos basales del lóbulo inferior derecho. Este lóbulo se observa atelectásico y con una lesión quística que se extiende hasta el abdomen, con finos septos en su interior y escasa cantidad de contenido aéreo. Esta lesión estaba presente en exámenes previos y es compatible con un quiste hidatídico comunicado con el abdomen. Moderado derrame pleural derecho, loculado, asociado a neumotórax, también con signo de loculación de ambos. Disminución de volumen del lóbulo medio. Condensación del lóbulo superior derecho. En la región inferior existe una burbuja aérea antero lateral que se comunica con el abdomen y es compatible con un defecto diafragmático a este nivel. En el hemitórax izquierdo se observa leve derrame pleural asociado a condensación atelectásica del lóbulo infeior y opacidades en vidrio esmerilado en el lóbulo superior superior derecho, estas últimas inespecíficas. Grandes vasos de configuración y calibre normal. Corazón de tamaño conservado. No se observa linfonodos hiliares o mediastínicos aumentados de tamaño.
Impresión diagnóstica: Hidroneumotórax derecho loculado. Quiste hidatídico pulmonar en el lóbulo inferior comunicado con el abdomen. Pequeño defecto antero lateral del diafragma que comunican el abdomen con la cavidad pleural. No se observa una evidente comunicación con el tubo digestivo pero esta no puede ser descartada. Leve derrame pleural izquierdo asociado a condensación atelectásica del lóbulo inferior.